HALLAZGOS: Tráquea y bronquios permeables, de calibre normal. Divertículo traqueal. No se observan focos de condensación ni nódulos mayores de 5 mm. Superficies pleurales normales, sin derrame. Aorta ascendente aumentada de calibre, mide 42 mm en la región ascendente. La raíz, el cayado y aorta descendente de calibre normal. Arteria pulmonar de calibre conservado. Corazón aumentado de tamaño a expensas del VI. El VD se ubica a 15 mm del esternón. No se observan calcificaciones valvulares. Linfonodos hiliares y mediastínicos de tamaño normal. No se identifican lesiones óseas.
IMPRESIÓN DIAGNÓSTICA: Cardiomegalia. Dilatación de la aorta ascendente.